Informe de TC de tórax
Hallazgos: Tronco de arteria pulmonar de calibre normal. Ya no es visible el defecto que fue descrito en el lóbulo superior derecho, así como tampoco otras imágenes de tromboembolismo. Corazón de tamaño normal, sin dilatación de cavidades derechas. Aorta torácica de calibre conservado. No hay dilatación de las arterias bronquiales. Tráquea, bronquios principales permeables, pulmones adecuadamente insuflados, sin demostrar áreas de consolidación. Superficies pleurales normales, sin derrame pleural.
Impresión diagnóstica: Examen negativo para tromboembolismo pulmonar.